Tomografía computada de tórax
Hallazgos: Árbol tráqueo-bronquial principal permeable. Grandes vasos mediastínicos de trayecto y calibre normal. Pulmones bien insuflados, sin sombras de condensación ni nódulos. No se observa derrame pleural. No se observa linfonodos mediastínicos aumentados de tamaño. Corazón de tamaño normal. Fractura de rasgo oblicuo, sin desplazamiento ni angulación significativos en el aspecto anterolateral de los arcos costales, tercero, cuarto , quinto y sexto derechos.
Impresión: Fracturas costales derechas.